TC de tórax
Hallazgos: Reservorio de quimioterapia en región pectoral derecha, con su extremo distal en vena cava superior. Árbol traqueo-bronquial principal permeable. Sin imágenes de condensación ni nódulos sospechosos. Superficies pleurales y pericardio sin alteraciones Corazón de tamaño normal. Grandes vasos mediastínicos de trayecto y calibre normales. No se observan linfonodos mediastínicos aumentados de tamaño. Leve bocio Esqueleto torácico con cambios degenerativos. Acuñamiento cuerpo vertebral T4. Sin lesiones traumáticas ni infiltrativas evidentes.
Impresión: Examen sin hallazgos sugerentes de diseminación secundaria, Sin cambios significativos respecto a examen previo